Descripción de hallazgos:
Árbol tráqueo-bronquial principal permeable. Grandes vasos mediastínicos de trayecto y calibre normal. Calcificaciones parietales del arco aórtico y arterias coronarias. Derrame pleural izquierdo con imágenes de engrosamiento focal de la pleura parietal y mediastínica, asociado a pequeño neumotórax ipsilateral. Tubo de drenaje pleural ingresando por sexto espacio intercostal izquierdo con su extremo distal en la base del hemitórax izquierdo en relación a aorta descendente. Mínimo derrame pleural derecho. Pulmón derecho bien insuflado. Pulmón izquierdo con atelectasia pasiva, mayor en el lóbulo inferior. Focos de condensación en el segmento apicoposterior del lóbulo superior izquierdo y basal posterior del lóbulo inferior izquierdo. Linfonodos mediastínicos de tamaño normal. Corazón de tamaño normal. Espondilosis dorsal. Enfisema subcutáneo de la pared costal izquierda.

Impresión diagnóstica:
Derrame pleural izquierdo con imágenes de engrosamiento de la pleura parietal y mediastínica. Focos de condensación en lóbulo superior e inferior del pulmón izquierdo. Los hallazgos antes descritos pueden presentarse en el contexto de un cuadro infeccioso (TBC) o un cuadro neoplásico, lo cual no es posible precisar con certeza en este estudio. Se sugiere controlar.